Informe de TC de tórax
Descripción de hallazgos: Árbol traqueobronquial permeable. Tubo endotraqueal con extremo distal de 46 mm de la carina. No se observan imágenes de condensación. Finas bandas atelectásicas en base pulmonar derecha Trayecto tubular hiperdenso en relación a la cisura menor, asociado a nódulos pleurales y engrosamiento pleural derecho de similares características, que pueden corresponder a secuelas de pleurodesis. Derrame pleural laminar bilateral. Pericardio sin alteraciones. Grandes vasos mediastínicos de calibre conservado. Ateromatosis en arco aórtico y coronarias. Corazón de tamaño conservado. Engrosamiento parietal concéntrico trilaminar del tercio esofágico inferior. No se observan linfonodos mediastínicos aumentados de tamaño. No se observa lesiones óseas destructivas en el estudio torácico. Secuela de fractura del quinto arco costal anterior derecho.
Impresión: Engrosamiento parietal del tercio esofágico inferior, de aspecto inflamatorio. Ateromatosis aórtica y coronaria. Derrame pleural laminar bilateral.